Informe de TC de tórax

Hallazgos:
Con respecto a examen previo ha disminuido significativamente el derrame pleural izquierdo, que se ve con tubo de drenaje tipo pigtail en su espesor. Placa pleural no calcificada, de menos de 5 mm. de espesor, en la región posterior izquierda. En el parénquima pulmonar no se demuestra nódulos ni masas pulmonares y ha disminuido significativamente la atelectasia incompleta del lóbulo inferior izquierdo, persistiendo atelectasia que no se modificó en posición prono. No se observa adenopatías mediastínicas. Tronco de la arteria pulmonar y la aorta torácica se ven de calibre normal, en la aorta hay múltiples placas ateromatosas mixtas que no comprometen el calibre luminal. Corazón de tamaño normal. No hay alteraciones pericárdicas.

Impresión:
Control de derrame pleural izquierdo, de menor cuantía y con menor atelectasia asociada que en examen previo.